Tomografía computada de tórax
Antecedentes: Fibrosis pulmonar, exacerbación. Se compara con examen de 2014.
Hallazgos: Examen limitado por artefacto de movimiento respiratorio. Vía aérea principal permeable, con algunas secreciones en el lumen de la tráquea. No se observa focos de condensación. Persiste el compromiso intersticial difuso caracterizado por opacidades reticulares, bronquiectasias y bronquiolectasias por tracción, de predominio periférico y basal, sin panalización, que no muestra progresión significativa respecto a examen previo. No se observa nódulos pulmonares sospechosos ni derrame pleural. Aumento de calibre del tronco de la arteria pulmonar hasta 33 mm. Calcificaciones parietales de la aorta y troncos supraaórticos. Corazón aumentado de tamaño. Calcificaciones coronarias y signos de cirugía de revascularización miocárdica. No se observa derrame pericárdico. Linfonodos mediastínicos de tamaño normal. Tiroides heterogénea, con algunos nódulos parcialmente calcificados. Pequeña hernia hiatal por deslizamiento. Cálculos calcificados en el lumen vesicular. Quistes renales bilaterales y calcificaciones en los senos renales de hasta 6 mm a izquierda. Filtro en vena cava inferior. Alambres de esternotomía continuos. No se observan lesiones óseas destructivas.
Impresión: Enfermedad pulmonar difusa con fibrosis, sin cambios significativos respecto a examen previo. Dilatación del tronco arteria pulmonar sugerente de hipertensión pulmonar. Cardiomegalia. Ateromatosis aortocoronaria. Nódulos tiroideos. Pequeña hernia hiatal. Colelitiasis. Quistes y litiasis renal bilateral.